Tomografía computada de tórax

Hallazgos:
En el presente control persiste el extenso compromiso en vidrio esmerilado bilateral difuso, con patrón en mosaico, asociado a opacidades reticulares periféricas, bronquiectasias por tracción y panalización, mayor en las regiones basales. Quiste pulmonar en el lóbulo superior derecho de 2,8 cm. sin cambios al comparar con estudios previos. No se observan focos de condensación ni nódulos. Superficies pleurales normales. Ateromatosis aórtica y de arterias coronarias. Calcificaciones en el plano valvular mitral. Engrosamiento pericárdico. No se observa linfonodos hiliares o mediastínicos mayores de 10 mm. Glándulas suprarrenales normales. Colelitiasis.

Impresión:
Control enfermedad pulmonar intersticial difusa con signos de fibrosis. Ateromatosis aórtica y de arterias coronarias.